Descripción de hallazgos: Árbol traqueo-bronquial principal permeable. Tubo traqueal a 40 mm de la carina Pulmones hipoinsuflados, sin imágenes de condensación ni nódulos. Derrame pleural bilateral moderado, asociado a atelectasias pasivas, de mayor cuantía que en examen anterior. Leve derrame pericárdico. Corazón de tamaño levemente aumentado de forma global. Grandes vasos mediastínicos de trayecto y calibre normales. Tronco de la arteria pulmonar presenta diámetro de 28 mm. Como variantes anatómicas se aprecia nacimiento de la arteria carótida izquierda del tronco braquiocefálico y arteria vertebral izquierda con origen en el arco aórtico. No identifico defectos de llene significativos en arterias segmentarias o de mayor calibre en este estudio no angiográfico. No se observan linfonodos mediastínicos aumentados de tamaño. Pequeños nódulos pre-esternales, podrían corresponder a linfoadenopatías. Tiroides de aspecto y realce heterogéneo. Esqueleto torácico sin lesiones traumáticas ni infiltrativas evidentes. Sonda enteral avanzada al estómago. Catéter venoso central yugular izquierdo con extremo distal insinuado en vena cava superior. Edema del tejido celular subcutáneo de la pared torácica superior y región cervical. Ascitis leve a moderada. Engrosamiento parietal trilaminar segmentario del colon transverso. Disminución de la concentración del contraste en ambos riñones.
Impresión: Control de tromboembolismo pulmonar reciente, sin signos de sobrecarga ventricular derecha. Derrame pleural bilateral de moderada cuantía asociado a atelectasias pasivas, de mayor magnitud que en examen anterior. Leve derrame pericárdico. Cardiomegalia leve. Imágenes sugerentes de pequeñas adenopatías pre-esternales. Ascitis leve a moderada. Engrosamiento parietal trilaminar segmentario del colon transverso, de aspecto edematoso-inflamatorio, de causa no evidente en este examen. Disminución de la concentración del contraste en ambos riñones, considerar nefropatía.